Hallazgos:
La raíz aórtica es de morflogía tricúspide, mide aproximadamente 2,4 cm porción anular. 3,6 cm porción sinusal. 2,6 cm unión sino-tubular. 3,1 cm aorta ascendente. Leves calcificaciones en el arco aórtico. Origen convencional de troncos supraaórticos, los que se ven permeables y sin estenosis. Aorta descendente de calibre normal, levemente tortuosa, y con discretos cambios ateromatosos caracterizados por placas calcificadas. No hay evidencia de hematoma mural ni disección. Corazón de tamaño normal, no hay derrame pericárdico. Arteria pulmonar de calibre normal (2,9 cm), se presenta permeable al igual que sus ramas principales intrapulmonares. Linfonodos mediastínicos paratraqueales, y subcarinales, de hasta 8 mm. No hay derrame pleural. Pulmones regularmente insuflados, bandas lineales de aspecto atelectásico en ambos lóbulos inferiores. No observo lesiones óseas sospechosas. Los cortes abdominales muestran una lesión quística de 2, 9 cm en la cola del páncreas.

Impresión:
Sin evidencias de síndrome aórtico agudo. La lesión quística del páncreas puede corresponder a un cisto-adenoma seroso. Adenopatías mediastínicas.